Hallazgos:
Árbol tráqueo-bronquial principal permeable. Aorta de calibre normal, con placas ateromatosas calcificadas en su pared. Pulmones bien insuflados, sin sombras de condensación ni nódulos. No se observa derrame pleural. No se observa linfonodos mediastínicos aumentados de tamaño. Corazón de tamaño normal.

Impresión:
Examen sin hallazgos patológicos.